TC de tórax

Hallazgos:
Árbol traqueo-bronquial principal permeable Tubo endotraqueal con extremo distal a 28 mm de la carina traqueal. Moderado derrame pleural bilateral, de mayor cuantía que examen previo asociado a atelectasias pasivas de ambos lóbulos inferiores y segmentos posteriores de lóbulos superiores Elevación del hemidiafragma derecho. No se observan focos de condensación ni neumotórax. Corazón de tamaño normal. No se observa derrame pericárdico. Grandes vasos mediastínicos de trayecto y calibre normales. Algunas placas calcificadas parietales aorticas aisladas. Catéteres venosos centrales subclavio derecho con extremo distal en vena cava superior en aurícula derecha y yugular derecho con extremo distal en áurica derecha. Linfonodos de paratraqueal inferior derecho e izquierdo de 10 mm, de mayor tamaño que examen previo Tubo enteral con extremo distal en estomago. Esqueleto torácico sin lesiones óseas destructivas. Cambios degenerativos multisegmentarios de la columna dorsal. Aumento de volumen y densidad de las partes blandas del tejido adiposo torácico compatible con edema

Impresión:
Moderado derrame pleural bilateral mayor que examen previo asociado a atelectasias pasivas bilaterales. Adenopatías paratraquiales inferiores bilaterales.